TOMOGRAFÍA COMPUTADA DE TÓRAX
HALLAZGOS: Vía aérea central permeable. Pulmones insuflados, de volumen y arquitectura conservados. Nódulo en vidrio esmerilado de 7 mm del lóbulo superior derecho (imagen 63). Nódulo sólido del lóbulo inferior derecho de 5 mm (imagen 177). Nódulo en vidrio esmerilado del lóbulo superior izquierdo (imagen 54). Nódulo sólido del lóbulo inferior izquierdo de 4 mm (imagen 226). Los nódulos mencionados además de otros menores a 5 mm permanecen estables, no se observan nuevos nódulos. Corazón y vasos mediastínicos de calibre y trayecto normal. No hay alteración de la pleura, ni el pericardio. No se demostró lesión ósea destructiva, cambios degenerativos disco vertebrales dorsales.
IMPRESIÓN: Nódulos pulmonares de naturaleza indeterminada, estables.